TOMOGRAFÍA COMPUTADA DE TÓRAX
DESCRIPCIÓN DE HALLAZGOS: Tráquea y bronquios permeables, de calibre conservado. Enfisema pulmonar centrolobulillar y paraseptal mayor en los lóbulos superiores. No se observan focos de condensación. Pequeño granuloma calcificado en el lóbulo inferior izquierdo. No se observa derrame pleural. Grandes vasos mediastínicos de trayecto y calibre conservados. Corazón de tamaño normal. Pericardio sin alteraciones. Linfonodos hiliares y mediastínicos de tamaño normal. No se observa lesiones óseas destructivas.
IMPRESIÓN: Examen sin hallazgos sugerentes de diseminación secundaria en el tórax.